Informe de TC de tórax
Antecedentes: Búsqueda de tumor primario, compromiso del estado general.
Hallazgos: Vía aérea principal permeable. No se observa focos de condensación ni nódulos pulmonares sospechosos. Superficie pleural lisa, sin derrame. Corazón de tamaño normal. Grandes vasos mediastínicos permeables y de calibre normal. No se observa adenopatías mediastínicas, hiliares ni axilares. Esqueleto torácico sin lesiones infiltrativas.
Impresión diagnóstica: Sin hallazgos patológicos.